Descripción de hallazgos: Vía aérea principal permeable. Tubo traqueal con extremo distal a 28 mm de la carina. Persisten la atelectasia del lóbulo inferior izquierdo y parcial del lóbulo inferior derecho, con imágenes sugerentes de ocupación bronquial de los segmentos del LII En el segmento anterior del lóbulo inferior derecho se ha agregado un foco consolidación peribronquial, de contorno levemente irregular y menor realce con el contraste respecto a las atelectasias ya conocidas. Grandes vasos del mediastino sin cambios. Corazón de tamaño normal. Pericardio sin derrame. Leve derrame pleural izquierdo y laminar derecho, sin variación significativa. No se observa linfonodos en mediastino mayores de 10 mm. Catéter central derecho con extremo distal en vena cava superior. Sonda enteral con extremo distal infradiafragmático.
Impresión: Se ha agregado un foco de condensación del segmento anterior de lóbulo inferior derecho. Persiste la atelectasia lobar inferior izquierda con imágenes sugerentes de contenido mucoso en sus bronquios segmentarios. La atelectasia parcial del LID no ha variado significativamente. Derrame pleural izquierdo leve y laminar derecho sin cambios.